DESCRIPCIÓN DE HALLAZGOS: Árbol traqueo-bronquial principal permeable. Escasas secreciones mucosas en tráquea. Engrosamiento de paredes bronquiales. Leve enfisema centrolobulillar en lóbulos superiores. Pulmones sin imágenes de condensación ni nódulos sospechosos. Atelectasia parcial de segmento basal posterior y lateral del lóbulo inferior izquierdo. Derrame pleural izquierdo laminar y derecho leve. Corazón de tamaño normal. Pericardio sin alteraciones. Ateromatosis calcificada aortica y de vasos supraaórticos. Lesión ovalada bien delimitada con densidad en rango líquido paratraqueal, de 30 mm. Pequeños ganglios paratraqueales calcificados y en el hilio pulmonar derecho. Grandes vasos mediastínicos de trayecto y calibre normales. No se observan linfonodos mediastínicos aumentados de tamaño. Esqueleto torácico sin lesiones traumáticas ni infiltrativas evidentes.
IMPRESIÓN DIAGNÓSTICA: Leve derrame pleural. Opacidades pulmonares de aspecto atelectásicas bibasales, no se demostró foco de condensación. Lesión mediastínica de aspecto quística no agresiva. Ateromatosis cálcica aórtica y coronaria.